Hallazgos:
Árbol traqueobronquial principal permeable. No se observa focos de condensación ni nódulos sospechosos.. Atelectasias subsegmentarias bibasales. Mínimo derrame pleural laminar izquierdo. Pericardio sin alteraciones. Corazón de tamaño normal. Principales vasos mediastínicos de trayecto y calibre normal. Moderada ateromatosis de la aorta y tronco braquiocefálico. El tronco de la arteria pulmonar mide 28 mm de diámetro. No se observaba adenopatías mediastínicas. No se observan lesiones óseas traumáticas ni destructivas en el esqueleto visualizado.

Impresión:
Ateromatosis aórtica y de vasos supraaórticos Atelectasias subsegmentarias bibasales.